Tomografía computada de tórax
Hallazgos: Árbol tráqueo-bronquial principal permeable. Enfisema paraseptal y centrolobulillar más evidente en el lóbulo superior derecho. Opacidades nodulares centrolobulillares bilaterales en los lóbulos superiores, más destacado a derecha. No se observan focos de condensación ni nódulos mayores de 3 mm. No se observa derrame pleural. Grandes vasos mediastínicos de trayecto y calibre normal. Placas de ateroma aorta y arterias coronarias. Corazón de tamaño normal. No se observan linfonodos mediastínicos aumentados de tamaño.
Impresión: Enfisema pulmonar. Signos de bronquiolitis respiratoria. Ateromatosis de aorta y coronarias.